Tomografía computada de tórax
Hallazgos: Aorta de trayecto y calibre normales. Válvula aórtica tricúspide. El origen de las arterias coronarias es desde los senos correspondientes. No se observa imagen de flap medio intimal, hematoma intramural ni ulcera penetrante. Pequeñas placas calcificadas en arco aortico distal, aorta descendente y aorta abdominal. Corazón de tamaño normal. Derrame pericárdico laminar inferior. No se observa neumotorax ni derrame pleural. Densidades lineales de aspecto residual en el lobulo superior derecho. Fibrosis periosteofitos en el segmento basal medial del lobulo inferior derecho. Tráquea y bronquios principales permeables.
Impresión: Sin evidencias de sindrome aórtico agudo.